TC de tórax
Descripción de hallazgos: Vía aérea principal permeable y de calibre conservado. No se observa focos de condensación ni nódulos pulmonares sospechosos. No se observa derrame pleural. El tronco de la arteria pulmonar mide 34 mm. Restantes vasos del mediastino de calibre y trayecto conservados. Corazón de tamaño normal. No se observa derrame pericárdico. Linfonodos mediastínicos de tamaño normal. Pequeñas imágenes hipodensas de la glándula tiroides. Esqueleto torácico sin lesiones traumáticas ni destructivas. Aumento de tamaño del hígado y disminución difusa de su densidad compatible con esteatosis.
Impresión: Aumento de calibre del tronco de la arteria pulmonar, que pudiera estar en contexto de hipertensión pulmonar.